Informe de TC de tórax
Hallazgos: Se logra buena opacificación de la arteria pulmonar y sus ramas. Leve artefacto por movimiento. No se observan defectos de llene en el árbol arterial pulmonar compatibles con trombos. Tronco de la arteria pulmonar de 26 mm de diámetro. Cámaras cardiacas de tamaño conservado, con relación VD/VI < 1. Grandes vasos mediastínicos sin alteraciones. No se observan linfonodos mediastínicos aumentados de tamaño. Superficies pleurales y pericardio sin alteraciones. Árbol traqueo-bronquial principal permeable. Atelectasia completa del lóbulo inferior izquierdo con respeto parcial del segmento superior. Bandas atelectasicas y fenómenos hipoventilatorios basales derechos. Enfisema paraseptal. No se observan nódulos mayores de 3 mm. Esqueleto torácico sin lesiones. Sonda enteral con extremo distal en antro gástrico.
Impresión diagnóstica: Examen sin evidencias de tromboembolismo pulmonar. Atelectasia de lóbulo inferior izquierdo. Enfisema paraseptal.